Hallazgos:
Árbol traqueo-bronquial principal permeable, con una imagen alargada en el interior del bronquio fuente izquierdo, que no se modifica post tos. Pulmones sin imágenes de condensación ni nódulos sospechosos. Opacidades nodulares de hasta 6 mm alargadas paracisurales derechas, posiblemente linfondos. Escasas bronquiectasias cilíndricas en los segmentos basales del lóbulo inferior derecho, algunas de ellas asociadas a densidades parenquimatosas en banda, de aspecto cicatricial. Mínimo engrosamiento septal en lóbulos superiores. No se observa derrame pleural. Pericardio sin alteraciones. Corazón de tamaño conservado. Calcificaciones mitroaórticas. Placas ateromatosas calcificadas en aorta y arterias coronarias. Como variante anatómica se observa el origen aberrante de la arteria subclavia derecha. Tronco de la arteria pulmonar de calibre aumentado, mide 32mm de diámetro. No se observan linfonodos mediastínicos aumentados de tamaño. Pequeña hernia diafragmática derecha de contenido adiposo y hernia hiatal por deslizamiento. Fracturas de 3ª , 4ª y 5a costillas anteriores izquierdas, con leve cabalgamiento y 4ª y 5ª derechas.

Impresión:
Escasas bronquiectasias basales derechas. Aumento de calibre del tronco de la arteria pulmonar, que pudiera traducir hipertensión pulmonar. Ateromatosis aorto-coronaria Fracturas costales bilaterales. Pequeña hernia hiatal.